Informe de TC de tórax

Descripción de hallazgos:
Árbol traqueo bronquial principal permeable. No se observa focos de condensación. Nódulos de 2 mm en el lóbulo superior izquierdo, descritos en el examen anterior, actualmente miden 3 mm (imágenes 63 y 100). Nódulo poligonal subpleural en el segmento superior del lóbulo inferior derecho, actualmente mide 8 mm. En el segmento basal lateral del lóbulo inferior izquierdo, nódulo de 3 mm de diámetro (imagen 222), que ya estaba presente en el examen anterior. Focos de vidrio esmerilado peribroncovascular en segmentos lateral del lóbulo medio, superiores y basales posteriores de los lóbulos inferiores, ya presentes en examen previo. Superficies pleurales y pericardio sin alteraciones. Corazón de tamaño normal, con calcificaciones coronarias. Grandes vasos mediastínicos de calibre y trayecto normales, ateromatosis cálcica aórtica y de vasos supraaórticos. No se observa linfonodos mediastínicos aumentados de tamaño. Glándula tiroides aumentada de tamaño, con nódulos bilaterales hipodensos, el mayor de ellos a izquierda de 20 mm, que se extiende al mediastino superior. Esqueleto torácico con evidencias de espondilosis multisegmentaria, sin evidencias de lesiones traumáticas ni infiltrativas.

Impresión:
Nódulos pulmonares pequeños izquierdos de naturaleza indeterminada, estables. Tenue vidrio esmerilado bilateral, presente en examen previo, que puede estar en el contexto de una enfermedad pulmonar intersticial leve. Ateromatosis aortocoronaria y de vasos supraaórticos. Bocio nodular.